TC de tórax
Descripción de hallazgos: Tráquea y bronquios principales permeables. No se observa focos de condensación pulmonar. Nódulo subsólido del segmento anterior del lóbulo superior izquierdo, mide 4mm (Imagen 135). Superficie pleural y pericárdica sin alteraciones. Corazón de tamaño normal. Grandes vasos mediastínicos de trayecto y calibre normales. Leve dilatación de arterias bronquiales hasta 3,2 mm. No se identifica linfonodos mediastinicos ni hiliares mayores de 10 mm. Espondilosis dorsal.
Impresión: Nódulo pulmonar subsólido izquierdo, inespecífico.